TC DE TÓRAX

HALLAZGOS:
Artefacto por movimiento respiratorio, mayor en las bases. Dispositivo de marcapasos en la región subcutánea torácica izquierda, que determina artefacto de endurecimiento del haz en los ápices pulmonares. Vía aérea principal permeable. No se identifica nódulos sospechosos ni condensaciones. Persiste compromiso intersticial subpleural bilateral caracterizado por retículo, bronquiolectasias por tracción, bandas parenquimatosas y algunos quistes, no se observa panalización; este compromiso permanece similar a examen previo. Superficies pleurales y pericárdica sin alteraciones. Corazón de tamaño aumentado a expensas de cámaras derechas y de la aurícula izquierda..Ateromatosis coronaria. Grandes vasos mediastínicos de calibre y trayecto conservados. La arteria pulmonar mide 29 mm. Extensa ateromatosis aortica y de vasos supraaórticos. No se observan linfonodos mediastínicos mayores de 10 mm. Esqueleto torácico sin lesiones agresivas. Espondilosis y osteocondrosis dorsal. Electrodos de marcapasos con extremos distales en aurícula y ventrículo derechos.

IMPRESIÓN:
Signos de enfermedad pulmonar intersticial, de patrón indeterminado, sin cambios significativos con respecto a estudio previo. Cardiomegalia. Ateromatosis coronaria, aórtica y de vasos supraaórticos.